TC de tórax
Hallazgos: Tráquea y bronquios permeables, de calibre normal. Parénquima pulmonar de estructura conservada, sin focos de condensación ni nódulos. Bandas lineales de aspecto residual en el lóbulo medio y língula. No se observa derrame pleural. Grandes vasos de trayecto y calibre conservado. Corazón de tamaño normal. Pericardio sin alteraciones. Linfonodos hiliares y mediastínicos normales. Cambios degenerativos en columna dorsal.
Impresión: Examen sin evidencias de diseminación secundaria intratorácica.